INFORME DE TC DE TÓRAX
DESCRIPCIÓN DE HALLAZGOS: Examen técnicamente adecuado, con buena opacificación de la arteria pulmonar y sus ramas principales y segmentarias. No se observan defectos de llene en el árbol arterial pulmonar compatibles con trombos. Tronco de la arteria pulmonar de 22 mm de diámetro. Cámaras cardiacas de tamaño conservado, con relación VD/VI < 1. No se observa derrame pericárdico. Grandes vasos mediastínicos sin alteraciones. Ateromatosis parcialmente calcificada en arco aórtico con extensión hacia los vasos supraaórticos. No se observan linfonodos mediastínicos aumentados de tamaño. No se observa derrame pleural Árbol traqueo-bronquial principal permeable. Atelectasias subsegmentarias bibasales. Focos de condensación y opacidades nodulares bilaterales multifocales, con opacidades en vidrio esmerilado periféricas, y discreto engrosamiento de las paredes bronquiales adyacentes, en los segmentos anterior de lóbulo superior derecho, segmento lateral del lóbulo medio, segmentos basales derechos, segmento anterior de lóbulo superior izquierdo y el segmento basal anterior del lóbulo inferior izquierdo, más prominentes a nivel basal derecho. Esqueleto torácico sin lesiones òseas traumáticas ni destructivas.
IMPRESIÓN DIAGNÓSTICA: Examen sin evidencias de tromboembolismo pulmonar. Focos de condensación y opacidades nodulares multifocales, asociado a opacidades en vidrio esmerilado y engrosamiento de las paredes bronquiales, sugerente de cuadro inflamatorio-infeccioso. Controlar en plazo prudencial. Leve ateromatosis aórtica